Descripción de hallazgos: Arbol tráqueo bronquial principal permeable. No se observan signos de condensación. Nódulo calcificado de 5 mm. en el segmento apical del lóbulo derecho. Algunas atelectasias subsegmentarias y opacidades subpleurales bibasales, por fenómenos hipoventilatorios (disminuyen en decúbito prono). Corazón de tamaño normal. No se observa derrame pleural ni pericárdico. Vasos mediastínicos de trayecto y calibre normal. No se observa linfonodos mediastínicos aumentados de tamaño. Tiroides aumentada de tamaño con nódulos bilaterales predominantes a derecha, algunos calcificados, el mayor de 20 mm. No se observan lesiones óseas traumáticas ni destructivas.
Impresión: Atelectasias bibasales. Bocio multinodular. Nódulo pulmonar calcificado derecho.